TC DE TÓRAX
HALLAZGOS: Vía aérea principal permeable. No se observa focos de condensación. Nódulo pulmonar de 4 mm en el segmento apical de lóbulo superior derecho (imagen 25). Dos pequeños nódulos de 3 mm en el segmento anterior de lóbulo superior izquierdo (imagen 45). Tenue opacidades reticulares pulmonares bilaterales, de predominio periférico, asociadas a vidrio esmerilado de distribución en parche y algunas bronquiolectasias por tracción, sin claro gradiente craneocaudal. No se observa panalización. Quiste pulmonar de 9 mm en el lóbulo inferior derecho. Atelectasias en lóbulo medio y lóbulos inferiores. No se observa derrame pleural. Tronco arteria pulmonar de calibre conservado. La aorta ascendente mide hasta 39 mm. Corazón de tamaño normal. Linfonodos mediastínicos menores de 10 mm. Imágenes quísticas hepáticas del lóbulo izquierdo de hasta 25 mm. Esqueleto sin lesiones destructivas.
IMPRESIÓN: Signos de enfermedad pulmonar difusa, con elementos de fibrosis, sin caracteres especificidad. Nódulos pulmonares bilaterales de naturaleza indeterminada.